Tomografía computada de tórax
Hallazgos: Examen con buena opacificación de la arteria pulmonar y sus ramas. Artefactos de movimiento respiratorio. No se observan defectos de llene en el árbol arterial pulmonar compatibles con trombos. Tronco de la arteria pulmonar de 37 mm de diámetro, de similar calibre que en estudio del 2012. Relación VD/VI menor a 1. Cardiomegalia a expensas de cámaras izquierdas. Resto de los grandes vasos mediastínicos sin alteraciones. Ateromatosis aortica y de vasos supraaórticos, calcificada. No se observan linfonodos mediastínicos mayores de 10 mm de diámetro menor. Superficies pleurales y pericardio sin alteraciones. Árbol traqueo-bronquial principal permeable. Pequeñas atelectasias lineales bibasales. Pulmones adecuadamente insuflados, sin imágenes de condensación ni nódulos sospechosos. Esqueleto torácico sin lesiones traumáticas ni destructivas evidentes.
Impresión diagnóstica: Examen sin evidencias de tromboembolismo pulmonar. Aumento del diámetro del tronco de la arteria pulmonar, sin cambios desde el año 2012, que pudiese reflejar signo de hipertensión pulmonar. Cardiomegalia a expensas de cámaras izquierdas. Ateromatosis aortica y de vasos supraaórticos. Pequeñas atelectasias lineales bibasales.